TOMOGRAFÍA COMPUTADA DE TÓRAX

HALLAZGOS:
Adecuado contraste de arteria pulmonar y ramas principales. Defectos de llene compatible con trombos, que comprometen la arteria pulmonar derecha y se extienden a las ramas lobares de este lado y ramas segmentarias y subsegmentarias en todos los lóbulos. A izquierda se observa defectos similares segmentarias en língula y subsegmentarios en lóbulo superior y basal posterior del lóbulo inferior. El tronco de la arteria pulmonar mide aproximadamente 26 mm. Corazón de tamaño conservado, con una relación VD - VI menor a 1. Linfonodos cervicales inferiores, paratraqueales superiores e inferiores derechos, prevasculares, subaórticos y subcarinales aumentados de tamaño, hasta 18 mm en la región subcarinal, con realce heterogéneo y áreas hipodensas. Linfonodos hiliares bilaterales a derecha de hasta 12 mm y a izquierda de 8 mm. Vía aérea principal permeable. Extenso enfisema pulmonar centrolobulillar y paraseptal, mayor en los lóbulos superiores. Masa pulmonar sólida subpleural que compromete el segmento apicoposterior del lóbulo superior izquierdo, con realce heterogéneo y calcificación puntiforme, que mide aproximadamente 31 x 43 mm. Nódulos sólidos pulmonares derechos, el mayor subpleural de 10 mm en el segmento superior del lóbulo inferior. Dos nódulos paravertebrales superiores derechos con centro hipodenso de 16 mm. Derrame pleural laminar derecho. No se observa neumotórax. Masa sólida con realce heterogéneo, que compromete las partes blandas de la pared torácica antero-lateral derecha y los arcos costales 6º y 7º, que mide aproximadamente 62 x 92 mm asociada a aumento de volumen de los planos musculares circundantes. Pequeñas imágenes focales hipodensas hepáticas y renales izquierdas de aspecto quístico.

IMPRESIÓN:
Tromboembolismo pulmonar central derecho y segmentario izquierdo, sin signos de sobrecarga ventricular. Masa pulmonar derecha de aspecto neoplásico. Nódulos pulmonares y paraverterbrales derechos sugerentes de implantes secundarios. Masa sólida de la pared torácica derecha compatible con implante secundario. Adenopatías mediastínicas e hiliares bilaterales. Extenso enfisema pulmonar. Derrame pleural laminar derecho.